Informe de TC de tórax
Descripción de hallazgos: Árbol traqueobronquial principal permeable. Atelectasia cicatricial con bronquiectasias por tracción en segmento medial del LM. Bronco estenosis moderada del interlobar derecho. Vidrio esmerilado y retículo con leve predominio hacia las bases pulmonares, que se revierte casi completamente al adquirir en prono, por lo impresiona como fenómeno de hipoventilación. Parénquima pulmonar sin imágenes de condensación ni nódulos sospechosos. No se parecía derrame pleural. Corazón de tamaño aumentado a expensas de aumento de tamaño de las cavidades derechas. Pericardio sin alteraciones. Adenopatía en el hilio pulmonar derecho de 16 mm, con realce heterogéneo (imagen 146), de aspecto sospechoso. Linfonodo paratraqueal inferior derecho calcificado. Linfonodo paracardíaco derecho de 5 mm. No se observa linfonodos mediastínicos aumentados de tamaño. Grandes vasos mediastínicos de trayecto y calibre normales. Tronco de la arteria pulmonar aumentado de diámetro, mide hasta 32 mm, sobrepasando al diámetro aórtico. Aumento del calibre de las ramas de la arteria pulmonar hacia la periferia. Como variante anatómica se aprecia un origen común del tronco braquiocefálico y de la carótida izquierda. No se aprecia lesiones óseas traumáticas ni destructivas. Quistes renales derechos.
Impresión: Adenopatía hiliar derecha de aspecto sospechoso. Signos de hipertensión pulmonar. Linfonodos hiliares y mediastínicos calcificados asociado a atelectasia cicatricial parcial del lóbulo medio, sugiere secuelas de infección granulomatosa.